Informe de TC de tórax
Descripción de hallazgos: Árbol traqueo-bronquial principal permeable. Engrosamiento bronquial y bronquiectasias cilíndricas en la língula. Las áreas de vidrio esmerilado parchado peribroncovascular bilaterales asociadas a bronquiolectasias por tracción, bilaterales, engrosamiento septal interlobulillar y retículo intralobulillar periférico persisten sin cambios. No se observa panalización. Las imágenes quísticas peribroncovasculares en el lóbulo medio no presentan variaciones. Bandas parenquimatosas el segmento lingular inferior, sin cambios. Nódulos sólidos de hasta 5 mm, ya visibles previamente, sin cambios significativos, los de mayor tamaño en el lóbulo superior derecho (imágenes 110 y 116). Micronódulos centrolobulillares periféricos en lóbulos superiores. Leve enfisema paraseptal en lóbulos superiores, sin variaciones. No se observa focos de condensación. No se observa derrame pleural ni neumotórax. Corazón de tamaño normal. No se observa derrame pericárdico. Calcificaciones coronarias Grandes vasos mediastínicos de trayecto normal. El tronco de la arteria pulmonar mide 32 mm. Adenopatía paratraqueal inferior derecha de 13 mm, sin cambios. Fracturas consolidadas del 6, 7º y 8° arco costal izquierdos. Cambios degenerativos de la columna toracolumbar, sin cambios.
Impresión: Enfermedad pulmonar intersticial difusa con algunos elementos de fibrosis, asociada a enfisema pulmonar, probablemente relacionada al tabaco, sin cambios significativos. Aumento del diámetro de la arteria pulmonar. Pequeños nódulos pulmonares, de naturaleza indeterminada, sin cambios. Adenopatía mediastínica derecha.